Descripción de hallazgos: Árbol traqueo-bronquial principal permeable. Pulmones sin imágenes de condensación ni nódulos pulmonares sospechosos. Pequeño nódulo adyacente a la cisura mayor derecha, de 3 mm con aspecto de linfonodo. Mínimo enfisema centroacinar y paraseptal. Superficies pleurales y pericardio sin alteraciones. Corazón de tamaño normal. Grandes vasos mediastínicos de trayecto y calibre normales. Ateromatosis aórtica. No se observa linfonodos mediastínicos aumentados de tamaño. No se observa lesiones óseas destructivas.
Impresión: Mínimo enfisema pulmonar. Ateromatosis aórtica.